TC de tórax

Hallazgos:
Árbol tráqueo-bronquial principal permeable. Se observan numerosas imágenes quísticas de forma y tamaño variable, bilaterales de predominio en lóbulos superiores, de hasta 35 mm. Imágenes espontáneamente hiperdensas en la superficie pleural a derecha, posiblemente material de pleurodesis. Nódulo pulmonar sólido en el segmento anterior del lóbulo superior de 5 mm (imagen 102). Nódulo sólido en el segmento ápico-posterior del lóbulo superior izquierdo, de 4 mm (imagen 143). Nódulo sólido en segmento basal posterior del lóbulo inferior derecho, que mide 5 mm (imagen 191). Leve neumotórax residual apical izquierdo. Pericardio sin alteraciones. Corazón de tamaño normal. Grandes vasos mediastínicos de trayecto y calibre normal. El tronco de la arteria pulmonar mide 27 mm. No observo linfonodos mediastínicos mayores a 10 mm. Esqueleto torácico sin lesiones traumáticas ni destructivas.

Impresión:
Enfermedad quística pulmonar, considerar entre los diferenciales Histiocitosis de células de Langerhans. Nódulos pulmonares de carácter inespecífico, se sugiere controlar. Neumotórax residual.